Hallazgos: Vía aérea principal permeable. Pulmones adecuadamente insuflados, sin imágenes de condensación ni nódulos sospechosos. Superficies pleurales y pericardio sin alteraciones. Grandes vasos mediastínicos de calibre conservado. Corazón de tamaño normal. No se observan linfonodos mediastínicos ni axilares aumentados de tamaño. Esqueleto torácico sin lesiones destructivas.
Impresión: Sin hallazgos patológicos.